Descripción de hallazgos:
Árbol traqueobronquial principal permeable. No se observan imágenes de condensación. No se observan nódulos sospechosos. Imagen triangular de 5 mm en el plano de la cisura menor, compatible con linfonodo. Superficies pleurales y pericardio sin alteraciones. Corazón de tamaño normal. Stent en la DA proximal. Grandes vasos de trayecto y calibre normal. Ateromatosis aórtica y de la bifurcación del tronco arterial braquicefálico derecho. Se identifica catéter venoso central subclavio derecho con extremo distal en el segmento distal de la vena subclavia ipsilateral. Adyacente a su trayecto y en relación al aspecto posterior del músculo pectoral mayor se identifica extenso proceso inflamatorio de la pared torácica en la región pectoral derecha caracterizado por pequeñas burbujas de gas, banda de líquido, y aumento de volumen y de la densidad del tejido adiposo adyacente y pequeña colección de 11 x 10 mm en el aspecto caudal del pectoral menor. Pequeñas imágenes de alta densidad lineales al interior del tronco venoso braquiocefálico y vena yugular derecha. Fractura antigua del cuerpo vertebral de L2.

Impresión:
Extenso proceso inflamatorio de partes blandas en región pectoral derecha, pequeña colección en el pectoral menor. Pequeñas imágenes densas en el eje venoso yugular derecho ¿calcificaciones versus fragmentos de catéter?.